Tomografía computada de tórax

Hallazgos:
Regular opacificación de la arteria pulmonar y sus ramas, en estas condiciones, no se observa defectos de llene en el árbol arterial pulmonar compatibles con trombos. El tronco de la arteria pulmonar mide 27 mm de diámetro. Cámaras cardiacas de tamaño conservado, con relación VD/VI < 1. Grandes vasos mediastínicos de trayecto y calibre habitual. Menor tamaño de la adenopatía paratraqueal inferior derecha, actualmente alcanza los 10 mm. Adenopatía subcarinal y sub aórtica, sin cambios. Pericardio sin alteraciones. Mínimo derrame pleural izquierdo, no presente previamente. Ha aparecido mínimo neumotórax apical-medial a derecha. Árbol traqueo-bronquial principal permeable. Las opacidades pulmonares han aumentado de densidad y presentan retracción, de modo que actualmente corresponden a consolidacion con distorsión arquitectural y patrón perilobulillar, manteniendo predominio basal - Posterior. Esqueleto torácico sin lesiones de aspecto agresivo. En la adquisición contrastada en fase venosa de muslos no se observa trombo en las venas profundas de la pelvis ni en EEII proximales.

Impresión:
Examen sin evidencia de tromboembolismo pulmonar ni trombosis venosa profunda actuales. Mínimo neumotórax derecho y derrame pleural izquierdo, no presentes previamente. Neumonía multifocal que muestra evolución a la organización de los focos.